INFORME DE TC DE TÓRAX

HALLAZGOS:
Árbol traqueo-bronquial principal permeable. Fino retículo subpleural, asociado a bronquiolectasias por tracción y tenue vidrio esmerilado evidente en periferia de lóbulo medio y LSD, con una opacidad de similares características pero de morfología nodular en el segmento apical del lóbulo superior derecho, de aproximadamente 31 mm en su eje mayor en el plano axial. No se observa nódulos sólidos ni focos de condensación. No se observa derrame pleural. Corazón de tamaño conservado. Pericardio sin alteraciones. Grandes vasos mediastínicos de trayecto y calibre normales. No se observa linfonodos mediastínicos, axilares, supraclaviculares ni de las cadenas mamarias aumentados de tamaño. Esqueleto torácico sin evidencia de lesiones traumáticas ni destructivas, con leves cambios degenerativos. Cambios postquirúrgicos de reconstrucción mamaria bilateral. Pequeño nódulo hipodenso en lóbulo tiroideo izquierdo, de 8 mm. Reservorio de quimioterapia en región pectoral anterior izquierda, conectado a catéter subclavio izquierdo, con extremo distal en vena cava superior.

IMPRESIÓN:
Cambios posiblemente actínicos en lóbulo medio y lóbulo superior derecho. Nódulo tiroideo izquierdo.